Hallazgos:
Árbol traqueo-bronquial principal permeable. Pulmones sin imágenes de condensación Pequeño nódulo en vidrio esmerilado de 4 mm (imagen 74) en la língula, inespecífico. Superficies pleurales y pericardio sin alteraciones. Corazón de tamaño normal. Grandes vasos mediastínicos de trayecto y calibre normales. Aorta con calcificaciones en su pared. No se observan linfonodos mediastínicos aumentados de tamaño. Esqueleto torácico sin lesiones óseas destructivas. Pequeños nódulos hipodensos tiroideos bilaterales.

Impresión:
Examen sin evidencias de diseminación secundaria. Ateromatosis aórtica.